INFORME DE TC DE TÓRAX
HALLAZGOS: Árbol tráqueo-bronquial principal permeable. Tubo de traqueostomia con extremo a 6 cm de la carina. Condensación y atelectasia del lóbulo inferior izquierdo y de parte del lóbulo inferior derecho, de similares características con respecto a estudio previo. Pequeños focos de relleno alveolar en lóbulos superiores, inespecíficos. Derrame pleural bilateral leve a derecha y moderado a izquierda, este último de leve mayor cuantía. Tubo de pleurostomía derecho con extremo en la región superolateral del espacio pleural. Escasas burbujas de aire de aspecto residual en el espacio pleural anterior derecho. Defecto de llene en vena yugular interna izquierda, compatible con trombo. Restantes vasos mediastínicos de trayecto y calibre normales. Ateromatosis aórtica y de troncos supraaórticos. Defectos de llene periféricos en ramas arteriales pulmonares para el lóbulo medio y segmento basal posterior del LID, este último presente en TC previas. Corazón de tamaño normal. Persiste el contenido de aspecto hemático en pericardio y tejido adiposo mediastínico anterior, sin variaciones significativas. No se observa linfonodos mediastínicos aumentados de tamaño. Catéter yugular derecho con extremo en aurícula derecha. Sonda enteral avanzada a abdomen. Ascitis severa y líquido perivesicular. Aumento de densidad del tejido adiposo subcutáneo toracoabdominal, compatible con edema.
IMPRESIÓN: Signos de tromboembolismo pulmonar derecho de aspecto no reciente. Derrame pleural bilateral, mayor a izquierda. Condensación y atelectasia de lóbulos inferiores. Trombosis parcial de vena yugular interna izquierda.